Tomografía computada de tórax

Hallazgos:
Examen con adecuada opacificación de la arteria pulmonar y sus ramas. Defecto de llene central y dilatación que compromete el origen de las arterias segmentarias apical y posterior del lóbulo superior derecho. Tronco de la arteria pulmonar de 30 mm de diámetro. Restantes grandes vasos mediastínicos permeables, de calibre normal. Ateromatosis aórtica. Corazón de tamaño normal, con relación VD/VI < 1. No se observa derrame pericárdico. No se identifican adenopatías. Leve derrame pleural derecho, con lóculo de 38 mm en el tercio medio. Vía aérea principal permeable. Foco de vidrio esmerilado y condensación en los segmentos basales del lóbulo inferior derecho. Atelectasias subsegmentarias bilaterales, de predominio en el lóbulo medio y los lóbulos inferiores. No se identifican lesiones óseas de aspecto agresivo. Hígado de contorno globuloso. Bazo aumentado de tamaño, mide 135 mm de longitud.

Impresión diagnóstica:
Tromboembolismo pulmonar segmentario apical y posterior del lóbulo superior derecho, sin signos de sobrecarga ventricular. Leve dilatación del tronco de la arteria pulmonar, inespecífico. Ocupación del espacio aéreo en los segmentos basales del lóbulo inferior derecho, posiblemente de origen infeccioso, con patrón atípico para COVID-19. Leve derrame pleural derecho, con un pequeño lóculo. Algunos signos de daño hepático crónico. Esplenomegalia.